Descripción de hallazgos:
Vía aérea central permeable. Persiste un nódulo paracisural de pequeño tamaño a izquierda, representado actualmente por una opacidad lineal de menos de 4 mm. No se han agregado nódulos pulmonares de aspecto sospechoso. Corazón y vasos del mediastino presentan características tomográficas normales, no hay adenopatías mediastínicas, hiliares ni supraclaviculares. No observo alteraciones sospechosas de la estructura ósea del tórax.

Impresión diagnóstica:
Sin evidencias de diseminación torácica ni variaciones significativas al comparar con estudio previo.